Tomografía computada de tórax
Descripción de hallazgos: Árbol tráqueo-bronquial principal permeable. Enfisema centrolobulillar y, en menor medida, paraseptal bilateral leve a moderado, con bulas apicales derechas de hasta 20 mm. No observo imágenes de condensación. No se observa nódulos pulmonares de aspecto sospechoso. Superficies pleurales y pericardio sin alteraciones. Corazón de tamaño normal. Calcificaciones coronarias. Stent en rama de arteria coronaria DA. Grandes vasos mediastínicos de trayecto y calibre conservado. Placas de ateroma hipodensas en la aorta y en el origen de los troncos supraaórticos, con mayor compromiso de la arteria subclavia izquierda. No se observa linfonodos mediastínicos aumentados de tamaño. Pequeño linfonodos hiliares izquierdos hasta 8 mm. Las paredes del esófago, a pesar de no estar distendido, impresionan algo engrosadas de forma concéntrica en sus tercios medio y distal, hallazgo inespecífico. Esqueleto óseo sin evidencias de lesiones óseas traumáticas ni destructivas evidentes.
Impresión: Enfisema pulmonar. Ateromatosis aortocoronaria y de troncos supraaórticos.